INFORME DE TC DE TÓRAX
HALLAZGOS: Aorta elongada y tortuosa, que junto a espondilosis de columna dorsal conforman opacidad retrocardiaca visible en radiografia. Arbol tráqueobronquial permeable. Dilataciones bronquiales en segmento basal posterior del lóbulo inferior derecho. Patrón en mosaico compatible con atrapamiento aéreo difusamente distribuido en ambos pulmones. Opacidad mal delimitada en vidrio esmerilado en el segmento posterior del lóbulo superior derecho de aspecto inespecífico. No se observan nódulos pulmonares mayores a 3 mm. No se observa derrame pleural. Grandes vasos mediastínicos de calibre normal. Calcificaciones parietales aórticas. Corazón de tamaño aumentado. Pericardio sin alteraciones. Múltiples linfonodos mediastínicos, el mayo de 7 mm de diámetro en su eje menor. Algunos Linfonodos calcificados a nivel de la ventana aortopulmonar. Litiasis renal bilateral. Prótesis metálica de hombro derecho. Pequeñas imágenes con densidad metalica en ubicación intraraquidea y espacio pericardiofrenico izquierdo.
IMPRESIÓN DIAGNÓSTICA: Signos de enfermedad de la vía aérea. Opacidad en vidrio esmerilado en el lóbulo superior derecho, posiblemente de origen inflamatorio infeccioso. Calcificaciones parietales y elongacion de la aorta. Cardiomegalia.